TC DE TÓRAX
HALLAZGOS: Examen técnicamente adecuado, con buena opacificación de la arteria pulmonar y sus ramas. No se observan defectos de llene en el árbol arterial pulmonar compatibles con trombos. Tronco de la arteria pulmonar de 22 mm y la aorta ascendente 29 mm de diámetro. Cámaras cardiacas de tamaño conservado, con relación VD/VI < 1. Grandes vasos mediastínicos sin alteraciones. Placas de ateroma hipodensas y parcialmente calcificadas, No se observan linfonodos mediastínicos aumentados de tamaño. Superficies pleurales y pericardio sin alteraciones. Árbol traqueo-bronquial principal permeable. Tubo endotraqueal ubicado a 12 mm de la carina. Pulmones adecuadamente insuflados, con focos de condensación atelectásicos de la cara posterior de los segmentos basales, posiblemente secundarios a aspiración. Bandas cicatriciales de língula. Lesiones osteolíticas difusas de esquelo óseo axial, en esternón, costillas y escápulas de aspecto secundario, con una fractura flexocompresiva de T8 con acuñamiento anterior.
IMPRESIÓN DIAGNÓSTICA: Examen sin evidencias de tromboembolismo pulmonar. Focos de condensación atelectásicos bibasales, que pueden estar en contexto de aspiración. Compromiso óseo difuso, considerar localizaciones secundarias.Fractura por aplastamiento de T8. Ateromatosis cálcica aórtica.